HALLAZGOS: En ambas superficie pleurales se observa placas no calcificadas, más abundantes a izquierda, donde la de mayor tamaño alcanza un espesor de 10 mm. Con respecto a estudio previo no han variado significativamente. Vía aérea central permeable. Escasa fibrosis cortical anterior en campo pulmonar izquierdo, con pequeñas calcificaciones. No observo nódulos o masas pulmonares sospechosos. En mediastino no se observa adenopatías, corazón y grandes vasos de calibre y trayecto normal, calcificación leve de aorta torácica. Cambios postquirúrgicos de mastectomía izquierda.
IMPRESIÓN DIAGNÓSTICA: Placas pleurales bilaterales, que permanecen estables, consistente con enfermedad pleural por exposición al asbesto. Ateromatosis aórtica.